Descripción de hallazgos:
Examen técnicamente adecuado, con buena opacificación de la arteria pulmonar y sus ramas. No se observan defectos de llene en el árbol arterial pulmonar compatibles con trombos. Tronco de la arteria pulmonar de 42 mm de diámetro. Cámaras cardiacas derechas prominentes, la relación VD/VI levemente mayor de 1. Aorta torácica dilatada en la región tubular, mide 43 mm. Cayado y aorta descendente y calibre normal. Ateromatosis cálcica del arco aórtico, aorta descendente, vasos supraaórticos y arterias coronarias. No se observan linfonodos mediastínicos aumentados de tamaño. Superficies pleurales y pericardio sin alteraciones. Árbol traqueo-bronquial principal permeable. Pequeño traqueocele posterolateral derecho, sin cambios. Trazas de enfisema centrolobulillar. Atelectasias subsegmentarias en lóbulos inferiores y medio. Leve derrame pleural derecho, sin cambios. Esqueleto torácico sin lesiones traumáticas ni infiltrativas evidentes.

Impresión:
Examen sin evidencias de tromboembolismo pulmonar. Hallazgos sospechosos de hipertensión pulmonar. Leve derrame pleural derecho. Resto sin variaciones.